Informe de TC de tórax

Descripción de hallazgos:
Árbol traqueo-bronquial principal permeable. Leve dilatación e irregularidad bronquial a izquierda. No se observa imágenes de condensación ni nódulos sospechosos. Granulomas calcificados bilaterales, el mayor de ellos en el LSI. Atelectasias basales bilaterales. Superficies pleurales y pericardio sin alteraciones. Corazón de tamaño normal. Grandes vasos mediastínicos de calibre y trayecto conservado. No se observa linfonodos mediastínicos mayores a 10 mm. Adenopatías hiliares derechas de 14 mm, no visibles en estudio previo. Han aparecido adenopatías axilares izquierdas de hasta 21 mm. Hernia hiatal por deslizamiento con ascenso de fondo y parte del cuerpo gástrico al tórax. Pequeñas hernias diafragmáticas posteriores con contenido adiposo. No se visualiza la glándula tiroides. Imagen densa de 2 mm de la mama derecha. Tejido mamario denso pseudonodular a izquierda.

Impresión:
Adenopatías hiliares derechas y axilares izquierdas, inespecíficas, no visibles en estudio previo. Hernia hiatal.